Tomografía computada de tórax

Descripción de hallazgos:
Adecuado contraste de la arteria pulmonar y sus ramas, sin defectos de llene sugerentes de trombos. Tronco arterial pulmonar de calibre normal. Corazón y restantes vasos del mediastino sin cambios. Atelectasias en banda bibasales. No se observa focos de condensación. Líquido pericárdico y pleural laminar. Catéter epicutáneo derecho con extremo en aurícula derecha. Resto sin cambios significativos.